Hallazgos: Examen limitado por artefacto de movimiento. Árbol traqueo-bronquial principal permeable. Importante derrame pleural derecho, mayor que en examen previo, asociado a condensación atelectásica del LID. Leve derrame pleural izquierdo, asociado a condensación atelectásica de los segmentos basales del LII, con persistencia de algunas imágenes redondeadas hipodensas en su espesor que pueden corresponder a pequeños abscesos, sin cambios significativos respecto al examen previo. Pequeño foco de condensación en el segmento lingular inferior, sin cambios significativos respecto a examen previo. No se observa neumotórax. Corazón de tamaño normal. No se observa derrame pericárdico. Catéter venoso central subclavio izquierdo con su extremo distal en vena cava superior. Adenopatías paratraqueales subcarinales y paraaórticas, de hasta 14 mm, similares a examen previo. Sonda enteral avanzada hasta el abdomen. Leve cantidad de líquido libre peritoneal perihepático y periesplénico, similar a examen previo.
Impresión diagnóstica: Focos de condensación pulmonar bilaterales, a izquierda con imágenes hipodensas que pueden corresponder a abscedación, similar a examen previo. Importante derrame pleural derecho, mayor que en examen previo Leve derrame pleural izquierdo, similar a examen previo. Resto del examen sin cambios significativos.